TC de tórax
Hallazgos: Tráquea y bronquios principales permeables. Sin focos de condensación pulmonar. Persisten dos pequeños nodulos de 5 mm en el lobulo inferior derecho (imagen 177, 254) sin cambios. No observo nuevos nódulos pulmonares. Pleura y pericardio sin alteraciones. Corazón de tamaño normal. Grandes vasos mediastínicos de calibre y trayecto normal. Linfonodos mediastínicos e hiliares menores a 10 mm. Sin lesiones óseas destructivas. Catéter venoso central con reservorio en hemitórax superior derecho y extremo distal en vena cava superior.
Impresión diagnóstica: Nódulos pulmonares derechos sin cambios.